Informe de TC de tórax

Descripción de hallazgos:
Leve artefacto por movimiento. Se logra adecuada opacificación de la arteria pulmonar y sus ramas principales. No se observan defectos de llene en el árbol arterial pulmonar compatibles con trombos. Tronco de la arteria pulmonar de 27 mm de diámetro. Cámaras cardiacas con relación VD/VI < 1, destaca engrosamiento miocárdico difuso en este estudio con artefacto por movimiento. Grandes vasos mediastínicos de trayecto y calibre normales, con algunas placas de ateromatosis parcialmente cálcica aórtica. No se observan linfonodos mediastínicos aumentados de tamaño. Algunos linfonodos hiliares calcificados. Superficies pleurales y pericardio sin alteraciones. No se observa derrame pleural. Árbol traqueo-bronquial principal permeable. Pulmones adecuadamente insuflados, sin imágenes de condensación. Pequeño nódulo poligonal de 3 mmen lóbulo superior derecho con aspecto de linfonodo intraparenquimatoso. Algunas bandas atelectasicas basales derechas y opacidades reticulares bibasales sugerentes de fenómenos hipoventilatorios. Esqueleto torácico sin lesiones.

Impresión diagnóstica:
Examen sin evidencias de tromboembolismo pulmonar. Engrosamiento miocárdico difuso, correlacionar con antecedentes clínicos. Ateromatosis aórtica.